Descripción de hallazgos: Examen técnicamente adecuado con buena opacificación del tronco arteria pulmonar y sus ramas. En este control se observa significativa resolución de las imágenes endoluminales bilaterales del árbol arterial pulmonar compatibles con trombos visibles en estudio previo, persistiendo un trombo parcialmente recanalizado en la rama de los segmentos basal anteromedial y lateral. El tronco de la arteria pulmonar mide 23 mm. Corazón de tamaño normal, con relación VD/VI menor a 1. Hipertrofia concéntrica del VI. Grandes vasos mediastínicos de calibre normal. Ateromatosis aortica, sin cambios. No se observan linfonodos mediastínicos ni hiliares aumentadas de tamaño. Superficie pleural y pericárdica sin alteraciones. Tráquea y bronquios principales permeables. No se observan focos de condensación pulmonar. Tampoco nódulos mayores de 5 mm de aspecto sospechoso. Esqueleto torácico sin lesiones destructivas evidentes.
Impresión: Significativa resolución del número los tromboembolismos pulmonares, con persistencia de trombo de aspecto crónico en arterias segmentarias del LII. No se observan nuevos trombos o signos de sobrecarga ventricular derecha. Hipertrofia concéntrica del VI.